Tomografía computada de tórax
Descripción de hallazgos: Tráquea y bronquios permeables. Leve engrosamiento bronquial bilateral. Extensas opacidades de relleno alveolar y vidrio esmerilado de distribución peribroncovascular y periféricas en todos los lóbulos. Algunas de estas opacidades tienen morfología nodular irregular y otras respetan lobulillos. No se observa derrame pleural. Aorta torácica de calibre conservado. Arteria pulmonar levemente dilatada, mide 30 mm. Corazón con prominencia del VI. Placas de calcio la pared aórtica. No se observan adenopatías hiliares o mediastínicas. Linfonodos cervicales inferiores y axilares normales. Cambios degenerativos de columna dorsal.
Impresión: Extensas opacidades de relleno alveolar y vidrio esmerilado parcheado bilateral, que impresionan en el contexto de un compromiso infeccioso, posiblemente viral.